DESCRIPCIÓN DE HALLAZGOS: Catéter de quimioterapia subclavio derecho con su extremo distal en vena cava superior. Árbol traqueobronquial principal de calibre conservado. Hernia hiatal. Placas pleurales calcificadas en relación al aspecto ántero-lateral de ambos lóbulos superiores. El nódulo apical derecho se encuentra sin cambios respecto a su tamaño. Fina banda atelectásica basal izquierda. No se observan imágenes de condensación. No hay derrame pleural ni neumotórax. Aorta torácica, tronco de arteria pulmonar y troncos arteriales supraaórticos de calibre conservados y permeables. Placa de ateromatosis cálcica a nivel del arco aórtico. Corazón de tamaño normal sin derrame pericárdico. .No se observan adenopatías mediastínicas.
IMPRESIÓN: Estudio sin signos actuales de diseminación intratorácica. Nódulo pulmonar derecho sin cambios respecto a su tamaño en relación a estudio previo. Ateromatosis cálcica aórtica. Hernia hiatal. Calcificaciones pleurales bilaterales.